TC de tórax

Hallazgos:
Árbol traqueo-bronquial principal permeable. Leve engrosamiento de las paredes bronquiales, con mayor compromiso en lóbulos inferiores. Elevación del hemidiafragma izquierdo. Pulmones hipoinsuflados. Pequeño condensación atelectasia subsegmenttaria biabasal. Tenue patrón en mosaico bilateral con mayor compromiso de lóbulo medio, língula y ambos lóbulos inferiores. Placa pleural calcificada aislada en la cara diafragmática derecha. Corazón de tamaño normal. Grandes vasos mediastínicos de trayecto normales. Arteria pulmonar levemente aumentada de tamaño, mide 32 mm. Adenopatías subcarinal y paretraqueal aumentada de tamaño hasta 15 mm. Esqueleto torácico sin lesiones. Aumento de tamaño tiroideo.

Impresión:
Leve engrosamiento de las paredes bronquiales asociado pequeña condensación atelectasia subsegmentaria bibasal. Tenue patrón en vidrio esmerilado, inespecífico. Placa pleural calcificada aislada a derecha. Adenopatías mediastínicas aisladas. Leve aumento de calibre de arteria pulmonar. Bocio tiroideo.